Tomografía computada de tórax

Hallazgos:
Árbol traqueo-bronquial principal permeable. Quiste aéreo de pared fina subpleural adyacente a la cisura mayor derecha. Nódulos pulmonares en seguimiento sin cambios significativos de morfología ni tamaño (imagen 57 y 80), el de mayor tamaño ubicado en el segmento medial del LM, mide 12 mm (imagen 191). No se observan imágenes de condensación. Superficie pleural y pericardio sin alteraciones. Corazón de tamaño conservado. Grandes vasos mediastínicos de trayecto y calibre normal. Linfonodos mediastínicos de tamaño conservado. Lesión esclerótica de centro hipodenso en T4, de similar tamaño, morfología y en estudio previo. Catéter con reservorio en la región torácica superior izquierda con extremo insinuado al cayado de la vena ácigos.

Impresión:
Nódulos pulmonares descritos, de tamaño estable. Lesión ósea de T4, sin cambios.